Tomografía computada de tórax
Descripción de hallazgos: Árbol traqueo-bronquial principal permeable. Pulmones adecuadamente insuflados, sin imágenes de condensación ni nódulos sospechosos. Nódulo sólido de 3 mm en segmento apicoposterior del LSI, sin cambios desde 2011. Dos nódulos pericisurales izquierdos de 3 mm, con aspecto de linfonodos intrapulmonares. Superficies pleurales y pericardio sin alteraciones. Corazón de tamaño normal. Grandes vasos mediastínicos de trayecto y calibre normales. Placas de ateroma hipodensas con calcificaciones en arco aórtico y aorta descendente. No se observa linfonodos mediastínicos aumentados de tamaño. Linfonodo hiliar derecho de 9 mm, sin cambios respecto a estudio de 2013. Esqueleto torácico sin lesiones traumáticas ni infiltrativas evidentes.
Impresión diagnóstica: Examen sin evidencia de diseminación de primario conocido. Ateromatosis aórtica.